TC de tórax
Hallazgos: Adecuado contraste de arteria pulmonar y ramas principales. No se observa defectos de llene sugerentes de trombos. Tronco de la arteria pulmonar de calibre normal. Corazón de tamaño normal, con una relación ventrículo derecho/ventrículo izquierdo menor de 1. Aorta torácica de calibre normal. Vía aérea principal permeable. No se observan imágenes de condensación. No se observa derrame pleural ni neumotórax. Linfonodos mediastínicos de tamaño normal. Pequeñas imágenes escleróticas de bordes bien definidos, de aspecto no agresivo en cuerpos vertebrales dorsales.
Impresión: Examen sin evidencias de tromboembolismo pulmonar.